INFORME DE TC DE TÓRAX
HALLAZGOS: Vía aérea principal permeable. No se observan focos de condensación ni nódulos pulmonares mayores de 3 mm. No se observa derrame pleural. Grandes vasos mediastínicos de trayecto y calibre conservados. Placas calcificadas parietales aórticas y en troncos supraaórticos. Corazón de tamaño normal. Calcificaciones en arterias coronarias. Linfonodos mediastínicos de tamaño normal. Aumento de tamaño de la glándula tiroides, especialmente del lóbulo izquierdo, con algunos nódulos hipodensos y calcificaciones en el parénquima. Cambios post quirúrgicos en esófago distal, con signos de esófago-entero anastomosis. Pequeña imagen nodular esclerótica en el cuerpo vertebral T4, posiblemente foco de enostosis. Nódulo de baja densidad en el tejido adiposo subcutáneo de la pared torácica a nivel de la línea media, de 10 mm, inespecífico.
IMPRESIÓN DIAGNÓSTICA: Ateromatosis cálcica aórtica y de arterias coronarias. Bocio nodular.